Descripción de hallazgos: Examen limitado por artefactos de movimiento. Se logra opacificación adecuada de la arteria pulmonar, la cual es de calibre normal a nivel del tronco principal. No se observa defectos de llene endoluminales sugerentes de trombos. Arbol traqueobronquial permeable, con tubo orotraqueal bien posicionado. Pulmones poco insuflados, muestran condensaciones parenquimatosas bibasales hacia los segmentos posteriores, mayor a derecha. Leve derrame pleural a derecha. No se observan signos de neumotórax. Se observa linfonodos mediastínicos aumentados de tamaño. Corazón de tamaño normal con relación ventrículo derecho-ventrículo izquierdo menor a 1 y sin signos de derrame pericárdico. Aorta torácica de calibre normal, con un defecto de llene en relación su pared que podría corresponder a una placa ateromatosa parcialmente desprendida.
Impresión: Examen negativo para tromboembolismo pulmonar. Condensaciones pulmonares bilaterales, mayor a derecha. Derrame pleural a derecha.